HALLAZGOS: Se logra adecuado contraste a nivel de arteria pulmonar y ramas segmentarias. Persiste el trombo en la arteria pulmonar izquierda con extensión hacia rama lobar inferior y segmentaria para la língula. No se observan nuevas imágenes sugerentes de trombos. Arteria pulmonar a nivel de la bifurcación de calibre normal. Cámaras cardiacas de tamaño normal, sin desviación de septo y con relación VD/VI menor a 1. Grandes vasos mediastínicos de trayecto y calibre normal. Árbol tráqueo-bronquial principal permeable. Opacidades de relleno alveolar parcheadas, periféricas en LII y língula con leve disminución de las opacidades en vidrio esmerilado respecto a examen previo. Bandas atelectásicas basales derechas. Ya no se observa derrame pleural a izquierda. Nódulo de 3 mm en el segmento lateral de lóbulo medio, sin cambios. No se observa linfonodos mediastínicos aumentados de tamaño.
IMPRESIÓN: Tromboembolismo de arteria pulmonar izquierda con extensión lobar inferior y segmentaria hacia la língula sin signos de sobrecarga del ventrículo derecho sin cambios respecto a estudio previo Focos de condensación y vidrio esmerilado en el lóbulo inferior izquierdo y língula que corresponden a infarto pulmonar y/o hemorragia pulmonar sin cambios significativos.